INFORME DE TC DE TÓRAX

DESCRIPCIÓN DE HALLAZGOS:
Tráquea y bronquios principales permeables. Engrosamiento bilateral de las paredes bronquiales, especialmente en lóbulos inferiores. Múltiples focos de opacidad en vidrio esmerilado bilaterales de distribución en parche, algunos peribroncovasculares y otros de distribución periférica. Densidades pulmonares centrolobulillares de distribución en árbol en brote bilaterales, algo más destacado en el pulmón derecho. Imágenes nodulares de hasta 7 mm en segmento apical del lóbulo superior derecho y basal posterior del lóbulo inferior izquierdo. No se observa derrame pleural ni neumotórax. Grandes vasos mediastínicos de trayecto y calibre conservados. Corazón de tamaño normal. Linfonodos mediastínicos levemente aumentados de tamaño.

IMPRESIÓN:
Focos en vidrio esmerilado de aspecto infeccioso y bronquiolitis infecciosa bilateral.